Hallazgos: Se obtiene contraste adecuado de la arteria pulmonar. No se observa defecto de llene sugerente de trombo. Cámaras cardiacas de tamaño. Relación VD/VI menor de 1. Árbol tráqueo-bronquial principal permeable. Aorta de calibre normal. Pulmones hipoinsuflados. Abundantes bandas atelectasicas en ambos pulmones, predominantes en los lobulos inferiores. Escasas imágenes de enfisema paraseptaoparaseptal, Nodulo periferico de 5 mm en el segmento lateral del lobulo medio. No se observa derrame pleural. No se observa linfonodos mediastínicos aumentados de tamaño. Corazón de tamaño normal. Nodulo hipodenso de 2 cm de diametro en el lobulo tiroídeo derecho. Nodulos hipondensos en el espesor del higado de aspecto quistico.
Impresión: Examen negativo para tromboembolismo pulmonar.